Informe de TC de tórax
Hallazgos: No se observan defectos de llene en el árbol arterial pulmonar compatibles con trombos. Tronco de la arteria pulmonar de 19 mm de diámetro. Cámaras cardiacas de tamaño conservado, con relación VD/VI < 1. Grandes vasos mediastínicos de calibre conservado. Como variante anatómica, la arteria carótida común izquierda se origina del tronco arterial braquiocefálico. No se observan linfonodos mediastínicos aumentados de tamaño. Superficies pleurales y pericardio sin alteraciones. Árbol traqueo-bronquial principal permeable. Enfisema centrolobulillar moderado. Opacidades reticulares subpleurales, posteriores, bilaterales, posiblemente secundarias a hipoventilación. No se observan imágenes de condensación ni nódulos mayores a 4mm. Esqueleto torácico sin lesiones traumáticas ni infiltrativas evidentes.
Impresión: Examen sin evidencias de tromboembolismo pulmonar. Enfisema centrolobulillar moderado.